TC DE TÓRAX
DESCRIPCIÓN DE HALLAZGOS: Árbol traqueo-bronquial principal permeable. Bronquiectasias cilíndricas en base pulmonar izquierda. Disminución de densidad de focos de condensación y vidrio esmerilado en lóbulos superiores. También se observa disminución de densidad de foco de condensación de lóbulo inferior izquierdo. Persisten opacidades en vidrio esmerilado bilateral pero han disminuido. Se ha resuelto el derrame pleural. Grandes vasos mediastínicos de calibre y trayecto conservados. Calcificaciones parietales en arco aórtico, vasos supraorticos y arterias coronarias. Corazón de tamaño normal. Han disminuido de tamaño adenopatías mediastínicas. Estructura ósea torácica sin lesiones destructivas o infiltrativas. Se ha instalado catéter subclavio derecho con extremo distal en vena cava superior. Hemivértebra superior izquierda. Resto del estudio sin cambios significativos.
IMPRESIÓN DIAGNÓSTICA: Disminución de los focos de condensación superiores y del lóbulo inferior izquierdo. Resolución del derrame pleural izquierdo. Ateromatosis aortica.